Tomografía computada de tórax

Hallazgos:
Tráquea y bronquios principales de calibre y trayecto conservado. Pulmones de volumen y densidad adecuada. No se identifica imagen de condensación ni masas en su parénquima. En el lóbulo superior derecho se identifica pequeño granuloma calcificado de 5 mm, de aspecto residual. Grandes vasos de calibre conservado. Cámaras cardíacas de tamaño adecuado, no se identifica derrame pericárdico. No se identifican adenopatías hiliares ni mediastínicas. No se observa derrame pleural ni neumotórax.

Impresión:
Control de neoplasia de colon operada, sin cambios respecto a examen previo.